INFORME DE TC DE TÓRAX
DESCRIPCIÓN DE HALLAZGOS: Árbol tráqueo-bronquial principal permeable. Tubo endotraqueal con extremo distal a 27 mm de la carina. Condensación y vidrio esmerilado en todo el lóbulo superior izquierdo con marcado engrosamiento septal interlobulillar a este nivel. Pequeños focos de vidrio esmerilado parcheados en el lóbulo medio, lóbulo superior izquierdo y ambos lóbulos inferiores. Derrame pleural bilateral, moderado a derecha y leve izquierda, asociadas a atelectasias pasivas. Corazón de tamaño normal, con relación VD/VI < 1. No se observa derrame pericárdico. Dilatación del tronco de la arteria pulmonar que alcanza un diámetro de 31 mm. Restantes vasos mediastínicos de trayecto y calibre normal. Tronco de la arteria pulmonar mide 29 mm en la bifurcación. No se observa linfonodos mediastínicos aumentados de tamaño. Sonda de alimentación con extremo distal en situación infradiafragmática.
IMPRESIÓN: Tromboembolismo pulmonar reciente de la rama arterial para el lóbulo superior derecho, sin signos de sobrecarga del VD. Dilatación del tronco de la arteria pulmonar. Focos de condensación y vidrio esmerilado de predominio en lóbulo superior derecho asociado a engrosamiento septal, que pueden corresponder a infarto o focos de hemorragia alveolar, dentro de otras opciones menos probables. Derrame pleural bilateral, mayor a derecha.